Informe de TC de tórax

Hallazgos:
Examen técnicamente adecuado, con buena opacificación de la arteria pulmonar y sus ramas. No se observan defectos de llene en el árbol arterial pulmonar compatibles con trombos. Tronco de la arteria pulmonar de 22 mm de diámetro. Cámaras cardiacas de tamaño conservado, con relación VD/VI < 1. Grandes vasos mediastínicos sin alteraciones. Linfonodo subcarinal de 10 mm, sin cambios. Leve cantidad de líquido pericárdico, de menor cuantía que en examen previo. Engrosamiento pleural difuso izquierdo con disminución de volumen del pulmón, asociado a leve derrame e imágenes hiperdensas lineales basales compatibles con cambios post pleurodesis. Árbol traqueo-bronquial principal permeable. Dos nódulos sólidos en el segmento lateral del LM, de 6 mm (imagen 185) y de 4 mm (imagen 208), sin cambios. Atelectasia parcial del LII, de menor cuantía que en examen previo. Esqueleto torácico sin lesiones traumáticas ni infiltrativas evidentes.

Impresión:
Examen sin evidencias de tromboembolismo pulmonar. Derrame pleural izquierdo leve, con cambios post pleurodesis. Linfonodo subcarinal aumentado de tamaño. Nódulos sólidos en LM sin cambios.